Hallazgos:
Árbol tráqueo - bronquial principal permeable. No se observa focos de condensación. En el segmento apical del lóbulo superior derecho se observa pequeño nódulo de 4 mm (imagen 95), sin cambios con respecto a estudio previo. No se observa nuevos nódulos pulmonares. Cambios cicatriciales post quirúrgicos en el lóbulo inferior izquierdo, sin cambios. Superficie pleural sin alteraciones. Corazón de tamaño normal. No se observa derrame pericárdico. Grandes vasos mediastínicos de calibre y trayecto normales. No se observa linfonodos mediastínicos aumentados de tamaño. Reservorio de quimioterapia subcutáneo en pared torácica izquierda, con su extremo distal en vena cava superior. Esqueleto torácico sin lesiones óseas traumáticas ni infiltrativas evidentes.

Impresión diagnóstica:
Pequeño nódulo pulmonar apical derecho, sin cambios con respecto a examen previo. Cambios postquirúrgicos del lóbulo inferior izquierdo.